HALLAZGOS: Árbol traqueo-bronquial principal permeable. Pulmones adecuadamente insuflados, sin imágenes de condensación. Nódulo pulmonar sólido en el segmento apical del lóbulo superior derecho de 6 mm (imagen 80). Superficies pleurales y pericardio sin alteraciones. Corazón de tamaño normal. Calcificación coronaria y del plano valvular aórtico. Grandes vasos mediastínicos de trayecto y calibre normales. Leve ateromatosis cálcica aórtica. No se observan linfonodos mediastínicos aumentados de tamaño. Hernia diafragmática posterior bilateral, con contenido adiposo, sin signos de complicación. Esqueleto torácico sin lesiones infiltrativas. Hemangioma del cuerpo de L1. Leve retrolistesis de L1 y L2. Calcificaciones en tejido mamario a izquierda, de hasta 10 mm.
IMPRESIÓN DIAGNÓSTICA: Nódulo pulmonar sólido derecho, indeterminado. Ateromatosis cálcica aórtica, coronaria y valvular aórtica. Leve retrolistesis de L1 y L2.